TC DE TÓRAX

HALLAZGOS:
Vía aérea principal permeable. No se observa focos de condensación ni nódulos pulmonares sospechosos. Superficie pleural sin alteraciones, no se observa derrame. Grandes vasos mediastínicos de calibre normal. Corazón de tamaño normal. No se observa adenopatías mediastínicas, hiliares ni axilares. Esqueleto torácico sin alteraciones.

IMPRESIÓN:
Sin hallazgos patológicos.